Informe de TC de tórax

Hallazgos:
Tráquea y bronquios principales permeables. Pulmones regularmente insuflados, sin imágenes de nódulos sospechosos. Nódulo densamente calcificado en el segmento basal lateral del lóbulo inferior derecho. No hay signos de linfangitis. Finas opacidades de atelectasia en los lóbulos inferiores. No observo adenopatías mediastínicas. Aorta torácica presenta una dilatación leve del arco, donde alcanza 4 cm. Arteria pulmonar de calibre normal. Corazón de tamaño normal. Calcificaciones coronarias. Elevación del hemidiafragma izquierdo. Fracturas costales izquierdas de aspecto antiguo.

Impresión diagnóstica:
Sin evidencias de diseminación de patología de base. Dilatación del arco aórtico, ya caracterizada en estudios previos.